HALLAZGOS:
Árbol traqueo-bronquial principal permeable. Mínimo enfisema centrolobulillar en los lóbulos superiores. Nódulo calcificado de 5mm en el segmento superior de la língula, benigno. No se identifica imágenes de condensación. Superficies pleurales y pericardio sin alteraciones. Corazón de tamaño normal. Grandes vasos mediastínicos de trayecto y calibre normales. No se observa dilatación de arterias bronquiales. No se observa linfonodos mediastínicos aumentados de tamaño. Esqueleto torácico sin lesiones traumáticas ni infiltrativas evidentes. Espondilosis dorsal. Pequeña hernia de Bochdalek izquierda con contenido graso.

IMPRESIÓN DIAGNÓSTICA:
Mínimo enfisema pulmonar.